Informe de TC de tórax
Descripción de hallazgos: Adecuado contraste de la arteria pulmonar y sus ramas principales. No se observa defectos de llene sugerentes de trombos. Tronco arterial pulmonar de calibre normal, mide 26 mm. Corazón globalmente aumentado de tamaño. Relación VD/VI menor de 1. Leve derrame pericárdico. Calcificaciones en el plano valvular aórtico. Aorta torácica permeable. Linfonodos mediastínicos de tamaño normal. Linfonodo axilar izquierdo de 19 mm. Moderado derrame pleural bilateral mayor a derecha. Vía aérea principal permeable. Atelectasia parcial de los lóbulos inferiores, lóbulo medio y língula. Engrosamiento septal y del intersticio axial bilateral. Esqueleto torácico sin lesiones infiltrativas. Nódulo sólido mal delimitado retroareolar izquierdo de 22 mm. Leve cantidad de líquido libre peritoneal perihepático.
Impresión diagnóstica: Sin evidencias de tromboembolismo pulmonar. Moderado derrame pleural bilateral, leve derrame pericárdico y mínima ascitis. Signos de edema pulmonar. Nódulo mamario retroareolar izquierdo que puede ser de origen neoplásico. Adenopatía axilar izquierda.